Hallazgos: Tráquea y bronquios principales permeables. Pulmones insuflados, presentando enfisema leve, de predominio en lóbulos superiores. Opacidad mal delimitada de relleno alveolar en el lóbulo medio, marginado por bronquiolitis, de aspecto inflamatorio. No observo nódulos pulmonares sospechosos. El corazón y grandes vasos del mediastino son de calibre y trayecto conservados, no observo adenopatías mediastínicas. Leve aumento de tamaño de ganglios hiliares derechos hasta aproximadamente 8 mm, posiblemente reactivos. La aorta torácica presenta calcificación moderada al igual que las arterias coronarias. Corazón de tamaño conservado.
Impresión diagnóstica: Opacidad en lóbulo medio con aspecto de foco neumónico asociado a adenopatías hiliares posiblemente reactivas, eventualmente controlar. Enfisema pulmonar leve. Ateromatosis aórtica y coronaria.